Hallazgos: Árbol tráqueo bronquial principal permeable, con secreciones bronquiales, mayor en lóbulos inferiores. No se observan evidentes lesiones nodulares endobroquiales. Estoma de traqueostomía (imagen 25). Engrosamiento bronquial asociado a focos de relleno alveolar en el LS y LID con vidrio esmerilado adyacente, peribronquial e imágenes nodulares en vidrio esmerilado centrolobulillares. Bandas atelectásicas subsegmentarias basales bilaterales. Superficies pleurales sin alteraciones. Corazón de tamaño normal. Pericardio sin alteraciones. Grandes vasos mediastínicos de trayecto y calibre conservado. Origen bovino de arteria carótida común izquierda. No se identifican linfonodos mediastínicos aumentados de tamaño. Linfonodo axilar izquierdo prominente. Pequeño foco esclerótico con centro hipodenso en el aspecto superior del cuerpo vertebral L1.
Impresión: El compromiso bronquial y pulmonar descrito impresiona en el contexto de un cuadro inflamatorio-infeccioso. Se sugiere controlar en 4-6 semanas